TOMOGRAFÍA COMPUTADA DE TÓRAX

HALLAZGOS:
Árbol tráqueo-bronquial principal permeable. Grandes vasos mediastínicos de trayecto y calibre normal. Pulmones regularmente insuflados, sin imágenes de condensación. Escaso enfisema centroacinar. Bandas atelectásicas bibasales. Nódulo sólido del segmento lateral del lóbulo medio de 2 mm. Nódulo en segmento apicoposterior del LSI de 2 mm. Nódulo sólido de 3 mm en segmento superior del LII. Imagen sugerente de irrigación sistémica en segmentos basales del lóbulo inferior derecho. No se observa derrame pleural. No se observa linfonodos mediastínicos aumentados de tamaño. Corazón de tamaño normal. Esófago dilatado, con contenido. Nódulo hipodenso tiroideo derecho de 4 mm.

IMPRESIÓN DIAGNÓSTICA:
Enfisema pulmonar. Pequeños nódulos pulmonares de naturaleza indeterminada. Nódulo tiroideo derecho, que se sugiere caracterizar con ecografía.